Tomografía computada de tórax
Descripción de hallazgos: Árbol traqueo-bronquial principal permeable. Cambios postquirúrgicos en relación a lobectomía inferior derecha. Múltiples nódulos sólidos pulmonares bilaterales. Actualmente los de mayor tamaño se ubican en el segmento apical y posterior del lóbulo superior derecho y miden 10 mm (imagen 73) y 13 mm (imagen 75), en el estudio previo medían 5 y 6 mm respectivamente. En el segmento anterior del mismo lóbulo se observa un nódulo sólido de similar tamaño (imagen 148) descrito en el estudio previo. Ha aparecido un nuevo nódulo sólido en el segmento anterior del lóbulo superior derecho (imagen 172) que mide 7 mm. El resto los nódulos pulmonares sin cambios significativos. Patrón en mosaico bilateral, compatible con bronquiolitis obliterante, de similares características. Banda atelectásica lingular. No se observa derrame pleural ni neumotórax. Engrosamiento de la pleura lateral derecha, de aspecto cicatricial, sin cambios. Corazón de tamaño normal. Grandes mediastínicos de calibre y trayecto conservado. Placas ateromatosas calcificadas de pared aórtica. No observan linfonodos mediastínicos aumentados de tamaño. Esqueleto torácico sin lesiones infiltrativas evidentes. Irregularidad de arcos posteriores costales derechos, de aspecto cicatricial y foco enostósico de glenoide derecha, sin variaciones. Hernia hiatal.
Impresión: Nódulos pulmonares superiores derechos de significativo mayor tamaño que en estudio anterior y aparición de un nódulo pulmonar derecho. Resto del estudio sin variaciones.